INFORME DE TC DE TÓRAX
HALLAZGOS: Árbol tráqueo-bronquial principal permeable. La aorta torácica presenta un segmento hipoplásico de aproximadamente 5cm de longitud que compromete el istmo y la aorta descendente proximal, en el tercio medio esta área se demuestra una estenosis focal, ubicada a 3,2cm del origen de la arteria subclavia izquierda, donde presenta diámetros de 9 x 12mm. (Área aproximada de 0,96cm2). A nivel de la aorta ascendente el lumen tiene un área de 5,1 cm2, inmediatamente distal al origen de la arteria subclavia izquierda es de 2,4cm2, en el istmo 1,8 cm2, y distal al área hipoplásica 3,7cm2 No se observa dilatación de arterias intercostales, mamarias internas ni otras vías colaterales. No se observa calcificaciones aórticas. Pulmones adecuadamente insuflados. No se observa focos de condensación pulmonar ni nódulos. No hay evidencia de derrame pleural ni neumotórax. Linfonodos mediastínicos de tamaño dentro de límites normales. Corazón de tamaño normal sin signos de derrame pericárdico.
IMPRESIÓN: Signos de coartación aórtica yuxtaductal, asociada a hipoplasia del istmo. No se observa circulación colateral.